TOMOGRAFÍA COMPUTADA DE TÓRAX
HALLAZGOS: Examen técnicamente adecuado, con buena opacificación de la arteria pulmonar y sus ramas. Defectos de llene centrales para arterias subsegmentarias para todos los segmentos del lóbulo superior derecho, y en las arterias para los segmentos basal posterior y basal lateral del lóbulo inferior derecho, también se identifican defectos de llene centrales para las ramas de lingulares y subsegmentarias del segmento anterior del lóbulo superior izquierdo. Tronco de la arteria pulmonar de 26 mm de diámetro. Cámaras cardiacas de tamaño conservado, con relación VD/VI < 1. Grandes vasos mediastínicos sin alteraciones. Como variante anatómica se identifica el origen de la AC común izquierda desde el tronco braquiocefálico No se observan linfonodos mediastínicos aumentados de tamaño. Superficies pleurales y pericardio sin alteraciones. Árbol traqueo-bronquial principal permeable. Pulmones adecuadamente insuflados, sin imágenes de condensación ni nódulos mayores de 6 mm. Bandas atelectásicas subsegmentarias en el segmento superior del lóbulo inferior derecho y en el segmento basal lateral del lóbulo inferior izquierdo. Espondilosis dorsal.
IMPRESIÓN: Signos de tromboembolismo pulmonar de aspecto agudo, con compromiso de ramas subsegmentarias para todos los segmentos del lóbulo superior derecho, arterias para los segmentos basal posterior y basal lateral del lóbulo inferior derecho, ramas pediculares y ramas subsegmentarias del segmento anterior del lóbulo superior izquierdo. Sin signos de sobrecarga cardíaca derecha.